Descripción de hallazgos: Examen técnicamente adecuado, con buena opacificación de la arteria pulmonar y sus ramas. No se observan defectos de llene en el árbol arterial pulmonar compatibles con trombos. Tronco de la arteria pulmonar de 29 mm de diámetro. Cámaras cardiacas de tamaño conservado, con relación VD/VI cercana a 1. cardiomegalia. Grandes vasos mediastínicos sin alteraciones. Ateromatosis calcica aortica No se observan linfonodos mediastínicos aumentados de tamaño. Superficies pleurales y pericardio sin alteraciones. Árbol traqueo-bronquial principal permeable. Leve engrosamiento peribronquial basal. Pulmones parcialmente insuflados, con vidrio esmerilado y atrapamiento aereo bilateral, sin imágenes de condensación ni nódulos. Esqueleto torácico con cambios degenerativos.
Impresión: Examen sin evidencias de tromboembolismo pulmonar Cardiomegalia. Vidrio esmerilado y atrapamiento aereo bilateral.